ANTECEDENTES CLÍNICOS: Fractura patológica esternal. Obs neoplasia.
HALLAZGOS: Examen realizado en espiración. Vía aérea permeable. No se observan focos de condensación o nódulos mayores de 5 mm. Banda atelectásica en el segmento anterior del lóbulo superior derecho. Mínimo derrame pleural bilateral. Vía venosa en vena cava superior. Aorta de trayecto y calibre conservado, con calcificaciones parietales. Arteria pulmonar de calibre normal. Corazón de tamaño normal. Leve cantidad de líquido pericárdico. Adenopatía paracardiaca derecha de 10 mm, restantes linfonodos mediastínicos e hiliares de tamaño normal. Fractura conminuta del cuerpo del esternón, asociado a aumento de partes blandas y colección retroesternal de 60 x 54 x 26 mm levemente hiperdensa en forma espontánea, sin realce tras la administración de medio de contraste, que se extiende hacia anterior hasta el plano muscular y hacia posterior al mediastino, contactando el pericardio, esta colección contiene pequeños fragmentos óseos. Fractura del aspecto anterior del lado tercera costilla izquierda, adyacente a la unión costocondral, levemente desplazada y con leve aumento de partes blandas adyacente. Acuñamiento del cuerpo vertebral T12-10, con leve retropulsión del muro posterior y leve acuñamiento de cuerpos vertebrales lumbares. Ovillo vascular en el espesor del músculo serrato izquierdo con aspecto de una malformación arteriovenosa.
IMPRESIÓN: Fractura conminuta esternal asociada a colección líquida con contenido hemático, según lo descrito. Fracturas costal anterior izquierda y vertebral dorsal baja. Derrame pleural laminar bilateral. Ateromatosis aórtica. MAV muscular torácica izquierda.